Tomografía computada de tórax

Hallazgos:
Árbol traqueo-bronquial principal permeable, con leve engrosamiento de la pared bronquial de los lóbulos inferiores. Moderado enfisema centrolobulillar y paraseptal difuso bilateral, de predominio superior. Bronquiectasias y bronquiolectasias por tracción periféricas en los lóbulos inferiores, asociadas a focos de panalización y osificaciones dendriformes. Hallazgos de similares características en comparación a estudio previo. No se observa imágenes de condensación ni nódulos pulmonares sospechosos. No se observa derrame pleural ni pericárdico. Defecto diafragmático posterior izquierdo con contenido adiposo. Cardiomegalia difusa. Calcificaciones en arterias coronarias y signos de revascularización miocárdica. Grandes vasos mediastínicos de trayecto y calibre normales. Ateromatosis cálcica aórtica y de vasos supraaórticos. No se observa linfonodos mediastínicos aumentados de tamaño. No se observa lesiones óseas infiltrativas. Cifosis incrementada en cuerpos dorsales bajos. Reservorio de quimioterapia en pared torácica izquierda, con extremo distal del catéter en vena cava superior. Alambres de esternotomía alineados y continuos. Electrodos epicárdicos. Hernia hiatal por deslizamiento.

Impresión:
Moderado enfisema pulmonar y signos de enfermedad pulmonar difusa fibrosante, con patrón de UIP, estable. Ateromatosis aórtica y coronaria. Hernia hiatal. Cardiomegalia.